TOMOGRAFÍA COMPUTADA DE TÓRAX

DESCRIPCIÓN DE HALLAZGOS:
Árbol tráqueo-bronquial principal permeable. Pulmones bien insuflados, opacidades de relleno alveolar nodulares, confluentes, de predominio periboncovascular en segmento medial del lóbulo medio y en menor medida en segmentos basales medial y posterior del LID. No se observa derrame pleural. No se observa linfonodos mediastínicos aumentados de tamaño. Grandes vasos mediastínicos de trayecto y calibre normal. No se observan defectos de llene compatibles con trombo. Corazón de tamaño normal. Pericardio sin alteraciones. Fractura con leve conminución y con un rasgo principal oblicuo del manubrio esternal, con compromiso de la superficie articular izquierda. Persiste el hematoma en el mediastino anterior de 67 x 10 x 80 mm, sin cambios significativos respecto a TC de cuello contemporáneo. No se observan signos categóricos de sangrado activo en este nuevo estudio. Aumento de volumen y de densidad de las partes blandas pre-esternales, en contexto traumático reciente.

IMPRESIÓN DIAGNÓSTICA:
Fractura del manubrio esternal asociado a hematoma de mediastino anterior según lo descrito, sin signos de sangrado activo actual. Opacidades de relleno alveolar de predominio peribroncovascular en lóbulos medio y LID de probable etiología inflamatoria-infecciosa.